Hallazgos:
Se logra adecuado contraste a nivel de arteria pulmonar y ramas segmentarias. Defecto de llene sugerente de trombo, que compromete la rama segmentaria del lóbulo inferior de la arteria pulmonar izquierda. Arteria pulmonar a nivel de la bifurcación se encuentra aumentada de calibre normal, mide 32mm. Cámaras cardiacas aumentadas de tamaño normal, con desviación izquierda del septo y con relación VD/VI mayor 1. Árbol tráqueo-bronquial principal permeable. Grandes vasos mediastínicos de trayecto normal. Opacidades pulmonares bilaterales centrales, en vidrio esmerilado, asociadas a engrosamiento septal, inespecíficas. Derrame pleural bilateral. Adenopatias pretraqueales e hiliares izquierdas, de hasta 17mm. Esófago dilatado, con contenido en su interior.

Impresión:
Tromboembolismo pulmonar que compromete la rama segmentaria del lóbulo inferior de la arteria pulmonar izquierda, con signos de sobrecarga. Los hallazgos descritos en el parénquima pulmonar son inespecíficos, pudiesen corresponder a edema o hemorragia alveolar. Derrame pleural bilateral. Adenopatias según lo descrito.